Tomografía computada de tórax

Descripción de hallazgos:
Vía aérea principal permeable. Focos redondeados vidrio esmerilado en todos los lóbulos de predominio periférico y en lóbulos inferiores. Nódulo sólido de 3 mm con patrón de calcificación benigno en segmento basal lateral izquierdo. No identifico derrame pleural ni neumotórax. Corazón de tamaño normal, sin derrame pericárdico. Grandes vasos mediastínicos de trayecto y calibre normales. Adenopatía hiliar derecha de 12 mm, axilares bilaterales y cervicales posteriores a derecha. No identifico adenopatías mediastínicas. Esqueleto torácico sin lesiones de aspecto agresivo.

Impresión:
Hallazgos concordantes con neumonía COVID-19. Adenopatía hiliar derecha, axilares ni bilaterales y cervical posterior derecha